TC de tórax

Hallazgos:
Árbol traqueo-bronquial principal permeable. Pulmones adecuadamente insuflados. Extenso foco de condensación con broncograma aéreo que compromete el segmento posterior del lóbulo superior derecho y todo el lóbulo inferior del mismo lado. No se observan nódulos pulmonares. Superficies pleurales y pericardio sin alteraciones. Corazón de tamaño aumentado. . Grandes vasos mediastínicos de trayecto y calibre normales. No se observan linfonodos mediastínicos aumentados de tamaño. Esqueleto torácico sin lesiones traumáticas ni infiltrativas evidentes.

Impresión:
Extenso foco de condensación del segmento posterior del lóbulo superior derecho y todo el lóbulo inferior derecho.